TC DE TÓRAX

DESCRIPCIÓN DE HALLAZGOS:
Árbol tráqueo-bronquial principal permeable. Leve engrosamiento bronquial bilateral. Grandes vasos mediastínicos de trayecto y calibre normal. Se observan algunas calcificaciones aórticas. Pulmones bien insuflados, sin imágenes de condensación. Leve enfisema de tipo centrolobulillar de predominio apical bilateral. Nódulo de 2 mm subpleural adyacente a la cisura mayor izquierda. Nódulo de 5 mm en el segmento lateral del LII. Nódulos ubicados en el plano de las cisuras de características morfológicas benignas. Bandas atelectásicas subsegmentarias en segmento superior del lóbulo inferior izquierdo. No se observa derrame pleural. No se observa linfonodos mediastínicos aumentados de tamaño. Corazón de tamaño normal.

IMPRESIÓN:
Leve enfisema centrolobulillar de predominio apical bilateral. Nódulos pulmonares de características benignas. Nódulos pulmonares izquierdos de naturaleza indeterminada